Hallazgos: Se obtuvo una representación adecuada del tronco y las ramas de la arteria pulmonar. El tronco de la arteria pulmonar mide 2.4 cm, y es permeable al igual que las ramas segmentarias y subsegmentarias. Llama la atención una disminución de calibre de la rama interlobar izquierda, lo que no ha cambiado respecto a estudios previos. La tráquea y los bronquios principales se ven permeables, marcada disminución de volumen con aspecto de atelectasia cicatricial de región medial del lóbulo superior derecho, y segmentos basales del lóbulo inferior izquierdo. La atenuación del parénquima aireado es no homogéneo. Elevación del hemidiafragma izquierdo. Hay varios focos de engrosamiento pleural en relación al lóbulo inferior derecho, lóbulo medio y paracisural derecho, ya presente en estudio previo y sin variación significativa. La aorta es de calibre normal, con calcificación parietal. Corazón de tamaño normal. No observo alteraciones pericárdicas.
Impresión diagnóstica: Sin evidencias de tromboembolismo actual. Elevación del hemidiafragma izquierdo. Atelectasia cicatriciales del lóbulo superior derecho y lóbulo inferior izquierdo. Focos de engrosamiento pleural ya presentes en estudio previo y sin variación. Ateromatosis aórtica.